Tomografía computada de tórax
Descripción de hallazgos: Arbol traqueobronquial principal permeable. Estructuras vasculares mediastínicas sin alteraciones. No se observa linfonodos mediastínicos aumentados de tamaño. Cámaras cardiacas de tamaño normal. No se observa nódulos pulmonares. En la pared torácica derecha se observa una masa de 8,3 cm de diámetro anteroposterior, 3,4 cm de diámetro transverso y 10 cm de diámetro craneo.caudal. Se ubica en el espesor del músculo oblicuo mayor y en su polo craneal presenta un pequeño loculo que aparentemente se introduce entre las fibras del músculo dorsal ancho.
Impresión: Tumor de la pared torácica, de estirpe lipomatosa, intramuscular.